HALLAZGOS: Árbol traqueo-bronquial principal permeable. Pulmones sin imágenes de condensación. Persisten sin cambios en tamaño ni en cantidad los nódulos descritos previamente. A modo de ejemplo, hay un nódulo subsólido de 7 mm en segmento basal lateral del LID (imagen 218). No han aparecido nuevos nódulos. Superficies pleurales y pericardio sin alteraciones. Grandes vasos mediastínicos de trayecto y calibre normales. Disminución de tamaño la adenopatía paratraqueal inferior derecha, mide 6 mm. Esqueleto torácico sin lesiones traumáticas ni infiltrativas evidentes. Foco de enostosis en cuerpo vertebral de T4. Reservorio en región pectoral derecha con catéter con extremo distal en vena cava superior. Nódulo tiroideo hipodenso izquierdo de 15 mm.
IMPRESIÓN DIAGNÓSTICA: Nódulos pulmonares bilaterales, sin cambios respecto a estudio previo. Nódulo tiroideo izquierdo.